TC de tórax
Descripción de hallazgos: Neumotórax derecho moderado. Tubo pleural en el quinto espacio intercostal derecho, con extremo distal en el aspecto posterior y superior del espacio pleural derecho. Tráquea y árbol bronquial principal permeable. No se observa focos de condensación. Líquido pleural laminar bilateral, mayor a derecha. En los lóbulos superiores se observa pequeñas y aisladas imágenes quísticas aéreas de pared fina, la mayor subpleural a derecha de 10 mm. Atelectasias en banda de los segmentos basal anterior y basal posterior del lóbulo inferior derecho. Corazón de tamaño normal, no se observa derrame pericárdico. Grandes vasos mediastínicos de calibre y trayecto normal. No se observa linfonodos mediastínicos aumentados de tamaño. Sin lesiones óseas de carácter agresivo. Nódulo hipodenso de 20 mm en el polo superior del riñón derecho, posiblemente quiste. Mínimo enfisema de partes blandas de la pared torácica a derecha.
Impresión: Moderado neumotórax derecho, drenado. Pequeños quistes aéreos en los lóbulos superiores, el mayor subpleural apical a derecha. Líquido pleural laminar bilateral, mayor a derecha.